INFORME DE TC DE TÓRAX
HALLAZGOS: Tráquea y bronquios principales permeables, de calibre normal. Derrame pleural severo a derecha con atelectasia completa del lóbulo inferior y parcial del lóbulo medio y superior. Engrosamiento nodular de la pleura parietal a derecha, con nódulos de hasta 12 mm en pared anterior (imagen 193). Sin condensación, nódulos ni neumotórax. No se observa linfonodos mediastínicos mayores de 10 mm. Adenopatías en cadena mamaria interna derecha. Corazón de tamaño normal. Sin derrame pericárdico. Nódulo en tejido adiposo paracardíaco derecho, de 10 mm. Grandes vasos mediastínicos de trayecto y calibre normal. Esqueleto torácico sin lesiones infiltrativas ni traumáticas evidentes. Cambios degenerativos de columna dorsal. Nódulo mama derecha con calcificaciones gruesas.
IMPRESIÓN: Derrame pleural severo a derecha asociado a engrosamiento nodular de la pleura parietal, considerar origen neoplásico como primera posibilidad. Adenopatías en cadena mamaria interna derecha. Nódulo paracardíaco derecho. Nódulo mamario izquierdo, para caracterización se sugiere estudio dirigido.